Hallazgos:
Se logra adecuado contraste a nivel de arteria pulmonar y ramas segmentarias. No se observa defectos de llene sugerentes de trombos. Arteria pulmonar a nivel de la bifurcación de calibre aumentado, mide 38 mm. Cámaras cardiacas derechas de tamaño aumentado, con desviación de septo y con relación VD/VI mayor a 1. Aumento de grosor de las paredes del VD. Imagen filiforme de medio de contraste en el aspecto auricular izquierdo del septo interauricular, que pudiera estar dado por pequeña CIA. Calcificaciones coronarias. Signos de cirugía de revascularización miocárdica. Se identifica como variante anatómica arteria subclavia aberrante derecha. Aorta elongada con de calibre normal, con escasas calcificaciones parietales. Árbol tráqueo-bronquial principal permeable. Pulmones sin imágenes de condensación. Nódulo sólido de 15 mm ovalado de contornos bien definidos y fina cola pleural en el segmento anterior del lóbulo superior izquierdo. Nódulos centrolobulillares en vidrio esmerilado mal definidos bilaterales de predominio en los lóbulos superiores y medio. Fina banda atelectásica basal posterior derecha. No se observa derrame pleural ni derrame pericárdico. No se observa linfonodos mediastínicos aumentados de tamaño. Alambres de esternotomía bien alineados e indemnes. Cambios degenerativos en columna dorsolumbar.

Impresión:
Examen sin evidencias de tromboembolismo pulmonar. Signos de hipertensión pulmonar. Nódulo sólido en el lóbulo superior izquierdo de naturaleza indeterminada. Nódulos centrolobulillares bilaterales que pudieran estar en el contexto de hipertensión pulmonar. Posible pequeña CIA.